TC de tórax

Hallazgos:
Examen técnicamente limitado por artefactos de movimiento respiratorio. No se observan defectos de lleno en el árbol arterial pulmonar compatibles con trombos en los segmentos arteriales evaluables. Tronco de arteria pulmonar de 26 mm de diámetro. Cámaras cardíacas de tamaño conservado, con relación VD/VI menor a 1. Calcificaciones coronarias. Grandes vasos mediastínicos sin alteraciones. Escasas calcificaciones parietales del arco aórtico y aorta descendente. No se identifican adenopatías mediastínicas. Árbol traqueo-bronquial principal permeable. Leve enfisema paraseptal y centrolobulillar de predominio en lóbulos superiores. Extensas opacidades en vidrio esmerilado difusas bilaterales, en todos los lóbulos pulmonares, respetando parcialmente los segmentos apical y ápico posterior. Engrosamiento paraseptal liso, de predominio en lóbulos superiores. Superficies pleurales y pericardio sin alteraciones. Esqueleto torácico sin lesiones traumáticas ni destructivas. De forma incidental se observan nódulo de 11 mm en la glándula suprarrenal izquierda, indeterminado.

Impresión:
Examen técnicamente limitado, sin evidencias de tromboembolismo pulmonar. Extensas opacidades en vidrio esmerilado difusas bilaterales, compatibles con neumonía COVID 19. Leve enfisema pulmonar. Ateromatosis aortocoronaria.